Hallazgos: Pulmones hipoinsuflados. Importante aumento de tamaño de la silueta cardiaca. Aorta elongada. La elongación de la aorta descendente provoca fenómenos de atelectasia compresiva en el parénquima pulmonar adyacente (lóbulo inferior izquierdo). El tronco y la arteria pulmonar y sus ramas se observan dilatados. También se observa dilatación de ramas arteriales intra pulmonares. No se observa masas mediastínicas. No se observa linfonodos mediastínicos aumentados de tamaño. Derrame pericárdico de leve cuantía. Derrame pleural izquierdo laminar. Calcificaciones parietales aórticas y en arterias coronarias.
Impresión diagnóstica: No se observa masa mediastínica. Cardiomegalia. Signos sugerentes de hipertensión pulmonar. Ateromatosis cálcica aórtica y coronaria. Derrame pericárdico y derrame pleural izquierdo laminares.